Hallazgos: Traquea permeable. Tubo orotraqueal en adecuada posición. Grandes vasos mediastínicos de trayecto y calibre normal. Atelectasia completa y condensación de ambos lóbulos inferiores. Derrame pleural laminar bilateral. No se observa linfonodos mediastínicos aumentados de tamaño. Corazón de tamaño normal.
Impresión: Atelectasia completa y condensación de ambos lóbulos inferiores.